Informe de TC de tórax

Hallazgos:
Árbol traqueo-bronquial principal permeable. No se observa nódulos pulmonares sospechosos. Corazón de tamaño normal. Grandes vasos mediastínicos de trayecto y calibre normales. No se observan linfonodos mediastínicos aumentados de tamaño. Incidentalmente se observa nódulo tiroideo, inferior derecho, mide 15 mm. Reservorio de quimioterapia en región pectoral derecha con extremo distal de su catéter en vena cava superior.

Impresión:
Examen sin evidencias de diseminación secundaria intratorácica. Nódulo tiroideo derecho.